TC DE TÓRAX
DESCRIPCIÓN DE HALLAZGOS: Árbol tráqueo-bronquial principal permeable. Grandes vasos mediastínicos de trayecto y calibre normal. Pulmones bien insuflados, sin imágenes de condensación. Se observan dos nódulos de 6 y 7 mm en la base pulmonar derecha, que no presentan cambios con respecto a examen previo de 2010. No observo nuevos nódulos. No se observa derrame pleural. No se observa linfonodos mediastínicos aumentados de tamaño. Corazón de tamaño normal. No se observa derrame pericárdico. Nódulos tiroideos a nivel del istmo, sin cambios. Hemangiomas hepáticos sin variaciones.
IMPRESIÓN: Nódulos pulmonares estables desde 2009. Nodulos tiroídeos y Hemangiomas hepaticos sin cambios.